Tomografía computada de tórax

Hallazgos:
Pulmones adecuadamente insuflados. En el segmento anterior del lóbulo superior izquierdo donde previamente se observaba un infarto pulmonar se observa una opacidad triangular con base pleural de aspecto cicatricial. Atelectasia subsegmentaria basal derecha con una bronquiectasia aislada. Superficies pleurales y pericardio sin alteraciones. Corazón de tamaño normal. Grandes vasos mediastínicos de trayecto y calibre normales. Calcificaciones en arco aórtico y en la arteria coronaria descendente anterior. No se observan linfonodos mediastínicos aumentados de tamaño. Múltiples lesiones osteolíticas de cuerpos vertebrales de columna torácica, la de mayor tamaño en cuerpo vertebral D8, costales, del manubrio esternal y del cuerpo del esternón de aspecto secundario, sin cambios.

Impresión:
Lesión de aspecto cicatricial en segmento anterior del lóbulo superior izquierdo. Pequeña atelectasia subsegmentaria basal derecha. Lesiones osteolíticas de columna torácica y esternón de aspecto secundario, sin cambios con respecto a examen previo.